Hallazgos:
Se obtiene adecuada opacificación de arteria pulmonar y sus ramas. Tronco de arteria pulmonar de calibre normal (2.32 cm.). No se observan imágenes endoluminales sugerentes de trombos. Corazón de tamaño normal. Arbol tráqueo bronquial principal permeable. Pulmones bien insuflados. No se observan imágenes de condensación ni derrame pleural. Dos pequeños nodulos no calcificados menores de 4 mm en lóbulos superior e inferior a izquierda. No se observa derrame pericárdico. No se observan adenopatías mediastínicas mayores a 10 mm.

Impresión:
Examen negativo para tromboembolismo pulmonar. Pequeños nódulos pulmonares de naturaleza posiblemente benigna.